Hallazgos:
Tráquea y bronquios permeables, de calibre normal. Enfisema centro-lobulillar y paraseptal con bulas apicales, sin cambios según informe de tomografía previa. No se observan focos de condensación ni nódulos sospechosos. No se observa derrame pleural. Grandes vasos mediastínicos de trayecto normal. Dilatación de aorta ascendente, mide 43 mm. Arterioesclerosis aórtica. Corazón de tamaño normal. Pericardio sin alteraciones. No se observan adenopatías hiliares o mediastínicas. En la estructura ósea se observan focos escleróticos en columna dorsal, costillas y cintura de escapulares, compatible con implantes secundarios. Disminución de altura del cuerpo vertebral de T2 y T5.

Impresión:
Metástasis óseas. Enfisema pulmonar. Arterioesclerosis aórtica. Dilatación de aorta ascendente.